TC de tórax

Hallazgos:
Examen limitado por artefacto de movimiento respiratorio y adquisición en espiración. Árbol traqueo-bronquial principal permeable, con una imagen nodular parietal traqueal izquierda, posiblemente secreciones. Áreas de vidrio esmerilado en posición gravitacional, probablemente por hipoventilación. No se observan focos de condensación. Nódulo de 2 mm y otro subsólido en segmento anterior del LSD, sin cambios. Superficies pleurales y pericardio sin alteraciones. Corazón de tamaño normal. Grandes vasos mediastínicos de trayecto y calibre normal. El tronco de la arteria pulmonar mide 27 mm. No se observa linfonodos mediastínicos ni hiliares aumentados de tamaño. Signos de espondilosis dorsal. Nódulos tiroideos bilaterales sin cambios.

Impresión:
Examen sin cambios significativos.